Tomografía computada de tórax
Hallazgos: Traquea y bronquios permeables, de calibre conservado. Parénquima pulmonar de estructura normal, sin focos de condensación. Las imágenes nodulares descritas previamente no presentan cambios. Pequeños nódulos calcificados bilaterales. No se observa derrame pleural. Grandes vasos del mediastino de trayecto y calibre conservado. Placas de calcio en la pared aórtica y tronco supraaórticos. Corazón de tamaño normal. Pericardio sin alteraciones. Linfonodos hiliares y mediastínicos de tamaño normal. No se observan adenopatías supraclaviculares o axilares. No se observan lesiones óseas destructivas.
Impresión: Examen sin cambios al comparar con estudio previo.